Tomografía computada de tórax
Hallazgos: Vía aérea principal permeable. La tráquea y los bronquios fuentes, así como el bronquio para el lóbulo superior izquierdo presentan engrosamiento nodular difuso calcificado, que predomina en el tercio inferior de la tráquea y en los bronquios fuentes, sin compromiso de la membrana posterior de la tráquea, algunos de estos nódulos protruyen hacia el lumen, el mayor calcificado de 3 mm en el bronquio fuente izquierdo. Estos hallazgos no determina estenosis significativa en el lumen de la vía aérea, el menor calibre de la tráquea transverso se encuentra a nivel del arco aórtico, donde alcanza 8 mm. No se observa focos de condensación ni nódulos pulmonares sospechosos. Pequeño nódulo pulmonar calcificado en el lóbulo medio, benigno. Superficie pleural lisa, sin derrame. Grandes vasos mediastínicos de calibre normal. Corazón de tamaño normal, no se observa derrame pericárdico. Algunos linfonodos mediastínicos prevasculares de hasta 7 mm. No se observa linfonodos mayores de 10 mm. Esqueleto torácico sin lesiones infiltrativas o traumáticas. Imagen focal hepática hipodensa en el lóbulo caudado de 12 mm, de aspecto quístico.
Impresión: Hallazgos compatibles con traqueobroncopatía osteocondroplástica.